Tomografía computada de tórax
Hallazgos: Árbol traqueo-bronquial principal permeable. Pulmones adecuadamente insuflados. Múltiples focos de opacidad parenquimatosa en vidrio esmerilado, periféricos, bilaterales, en todos los lóbulos pulmonares, algunos de ellos redondeados y con focos de condensación predominantemente en los lóbulos inferiores. No se observa derrame pleural. Corazón de tamaño normal. Superficie pericárdica sin alteraciones. Grandes vasos mediastínicos de trayecto y calibre normales. No se observan linfonodos mediastínicos ni axilares aumentados de tamaño. En el esqueleto torácico no se observan lesiones óseas destructivas. Densidad hepática disminuida en forma difusa. Vesícula biliar con múltiples cálculos de hasta 6 mm.
Impresión: Neumonía multifocal, con hallazgos altamente sugerentes de neumonía COVID 19. Esteatosis hepática. Colecistolitiasis.